TC de tórax
Antecedentes clínicos: Mixoma auricular izquierdo operado en mayor de 1016.
Hallazgos: Cámaras cardíacas de morfología conservada. No se observan masas o defectos de llene sospechosos de recidiva o lesión neoplásica en las cavidades cardíacas. Paredes auriculares bien definidas. Retornos venosos pulmonares y sistémicos normales. Aorta torácica y arteria pulmonar de calibre conservado. Troncos supraaórticos permeables y de calibre normal. No se observan adenopatías hiliares o mediastínicas. Tráquea y bronquios permeables. Parénquima pulmonar sin focos de condensación ni nódulos sospechosos. Suturas metálicas esternales.
Impresión: Mixoma auricular izquierdo operado. No se observan hallazgos sugerentes de recidiva o lesiones proliferativas de las cavidades cardiacas.